Tomografía computada de tórax

Descripción de hallazgos:
Pulmones poco inspirados. Se logra adecuado contraste de tronco de arteria pulmonar y sus ramas principales. No se observan defectos de llenado sugerente de trombosis. Tronco de la arteria pulmonar de calibre normal, mide hasta 25 mm. La relación del diámetro entre ventrículo derecho y ventrículo izquierdo es menor a 1. En el parénquima se observa vidrio esmerilado difuso y algunas densidades subpleurales hacia los segmentos posteriores, que impresiona estar en contexto de falta de inspiración. Opacidades lineales apicales bilaterales de aspecto residual. Se observa nódulo ovalado de 7 mm. en el segmento superior del lóbulo inferior derecho. No se observan focos de condensación. Arbol traqueo bronquial principal permeable. No se observa derrame pleural. Se observa engrosamiento pleural basal lateral derecho. No se observan linfonodos mediastínicos aumentados de tamaño. Corazón de tamaño normal. No se observa derrame pericárdico. Aorta de calibre normal, con placas de ateroma calcificadas.

Impresión:
Examen negativo para TEP. Ateromatosas calcificada de aorta torácica. Engrosamiento pleural basal derecho de aspecto inespecífico.